Informe de TC de tórax

Descripción de hallazgos:
Derrame pleural bilateral de escasa cuantía. Neumotórax bilateral laminar. Drenaje pleural derecho con su extremo distal en porción anterior y paramediastínico. El drenaje pleural izquierdo se observa también en posición paramediastínica. Ambos drenajes no guardan relación con los derrames. Focos de condensación en ambos lóbulos inferiores, los cuales no estaban presentes en TAC previo. Persisten algunas imágenes quísticas con contenido aereo, compatibles con zonas de laceración pulmonar. Numerosas fracturas costales bilaterales. Fractura clavicular izquierda. Fractura de esternón.